TC de tórax
Antecedentes clínicos de densidad del Ca de piel no melanoma en control. Se dispone de tomografía computada previa del 28 de Noviembre del 2017 para comparar. Hallazgos. Hipoinsuflación pulmonar. Tráquea y bronquios de calibre normal, permeable. Engrosamiento de las paredes bronquiales bilateral. Pequeñas tapones mucosos bronquiales bilaterales de predominio en ambos lóbulos inferiores y lóbulo medio. Nódulos centrolobulillares aislados bibasales. Bandas atelectásicas subsegmentaria en ambas bases pulmonares. Quiste pulmonar en lóbulo superior derecho e imágenes quísticas segmento basal posterior lóbulo inferior ipsilateral, sin cambios. No se han agregado lesiones nodulares pulmonares ni áreas de condensación. No hay evidencias de derrame pleural. Corazón aumentado de tamaño a expensas de cavidades izquierdas. Arteria pulmonar de calibre normal. Aorta de calibre normal, con placas de ateroma parcialmente calcificadas en las paredes. Calcificaciones en arterias coronarias. Ateromatosis en tronco vasculares supraaórticos que determinan área estenosis significativas. Sonda marcapaso bicameral con electrodos en aurícula derecha y en posición apical del ventrículo ipsilateral. No hay evidencia de adenopatías mediastino.No se han agregado lesiones óseas destructivas.
Impresión: Control Ca de piel. Examen sin evidencias de diseminación al tórax. Engrosamiento de las paredes bronquiales asocia enfermedad la vía aérea pequeña bilateral, y mínimo enfisema, sin cambios. Moderada ateromatosis aortocoronaria y de tronco vasculares supraaórticos. Resto sin variación.